TC de tórax

Hallazgos:
Árbol traqueobronquial principal permeable. Parénquima pulmonar sin imágenes de condensación. Nódulo pulmonar sólido de 7 mm en el segmento inferior de la língula (imagen 211). Superficies pleurales y pericardio sin alteraciones. Corazón de tamaño normal. Grandes vasos mediastínicos de trayecto y calibre normales. Linfonodo paratraqueal inferior derecho prominente, mide 11 mm. No se aprecia lesiones óseas traumáticas ni destructivas.

Impresión:
Nódulo pulmonar izquierdo sólido de 7 mm, se sugiere control en 3 a 6 meses.